Tomografía computada de tórax
Descripción de hallazgos: Árbol traqueo-bronquial principal permeable. Tubo traqueal a 24 mm de la carina. Sonda enteral avanzada a abdomen. Catéter venoso central yugular izquierdo, con extremo distal en vena innominada. Pulmones hipo insuflados, con focos de condensación - atelectasia en ambos lóbulos inferiores. Leve derrame pleural bilateral, mayor a derecha. Corazón de tamaño aumentado, con crecimiento predominante de aurícula derecha. Caja de marcapasos en región pectoral alta izquierda, con electrodo en ventrículo derecho. Grandes vasos mediastínicos de trayecto y diámetro normales.Tronco de la arteria pulmonar de calibre normal alto (30 mm). No se observa adenopatías mediastínicas ni hiliares en este estudio no contrastado.
Impresión: Focos de condensación-atelectasia bibasales. Leve derrame pleural bilateral, mayor a derecha. Cardiomegalia, sin cambios.